Hallazgos: Tubo adecuada representación del tronco y las ramas de la arteria pulmonar. Tronco de la arteria pulmonar de calibre normal, permeable hasta el nivel segmentario. No observo focos de condensación parenquimatosa pulmonar. Pequeños focos centrolobulillares de forma irregular en lóbulo superior derecho, inespecífico. No observo derrame pleural ni engrosamiento. Corazón de tamaño normal. Aorta torácica sin alteraciones parietales. No hay derrame pericárdico. En forma incidental se observa la glándula tiroides levemente aumentada de tamaño de aspecto multinodular.
Impresión: Sin evidencias de tromboembolismo pulmonar actual. Nódulos tiroídeos.